Informe de TC de tórax
Hallazgos: En el segmento basal lateral del lóbulo inferior izquierdo se identifica un nódulo de 4 mm de diámetro. El árbol traqueo bronquial principal se observa permeable. Estructuras vasculares mediastínicas sin alteraciones. No se observa linfonodos mediastínicos aumentados de tamaño. Cámaras cardiacas de tamaño normal.
Impresión: Pequeño nódulo pulmonar de naturaleza indeterminada.